INFORME DE TC DE TÓRAX
DESCRIPCIÓN DE HALLAZGOS: Árbol traqueo-bronquial principal permeable, con escasas secreciones y moderado engrosamiento bronquial de predominio central. Finas bandas atelectásicas bibasales. Micronódulos centrolobulillares periféricos en lóbulos superiores, sugerente de bronquiolitis respiratoria. Leve enfisema paraseptal y centrolobulillar pulmonar bilateral. Opacidad nodular en vidrio esmerilado de 5 mm en el segmento apical del LSD. Se observa además algunos nódulos sólidos pulmonares menores de 3 mm, inespecíficos. Extenso vidrio esmerilado pulmonar bilateral de distribución en parche, de leve predominio central, sin gradiente ápico basal. Este compromiso no se acompaña de elementos de fibrosis pulmonar. Superficies pleurales sin alteraciones. Corazón de tamaño normal. Leve cantidad de líquido pericárdico. Grandes vasos mediastínicos de trayecto y calibre normales. Mínima ateromatosis calcificada de las arterias subclavia derecha y tronco braquiocefálico izquierdo. No se observa adenopatías mediastínicas. Esqueleto torácico sin lesiones traumáticas ni infiltrativas evidentes. Hernia hiatal por deslizamiento con ascenso parcial del fondo gástrico al tórax. Nódulo sólido mamario derecho de 12 mm.
IMPRESIÓN DIAGNÓSTICA: Enfermedad pulmonar difusa sin elementos de fibrosis, caracterizada por vidrio esmerilado, que puede ser de origen inflamatorio. Se sugiere controlar en 6-8 semanas. Leve enfisema pulmonar. Hernia hiatal. Ateromatosis aórtica. Nódulo mamario derecho.